Descripción de hallazgos:
No se observan imágenes de condensación ni nódulos sospechosos. Algunas áreas focales de vidrio esmerilado en los segmentos basales posteriores de ambos lóbulos inferiores y en menor medida en el aspecto posterior del segmento superior del lóbulo inferior del derecho y segmento anterior del lóbulo superior derecho, que se mantienen durante la adquisición en prono. No visibles en estudio previo. Superficies pleurales y pericardio sin alteraciones. No se observan adenopatías mediastínicas ni hiliares mayores de 10 mm. Grandes vasos mediastínicos de trayecto y calibre normal. Corazón de tamaño normal. Glándula tiroides persiste aumentada de tamaño. Esqueleto torácico sin lesiones traumáticas o destructivas.

Impresión:
Control de sarcoma, sin evidencia de diseminación torácica Opacidades periféricas hacia la región posterior de lóbulos inferiores, sin caracteres de especificidad, se sugiere controlar.